TC de tórax
Descripción de hallazgos: Arbol tráqueo bronquial principal permeable. No se observan imágenes de condensación. Nódulo de 3 mm en el segmento lateral del lóbulo medio (imagen 104) . Nódulo subpleural de 4 mm en el segmento basal lateral derecho (imagen 117). Superficies pleurales y pericardio sin alteraciones. Grandes vasos mediastínicos de trayecto y calibre normales. Reservorio de quimioterapia en región infraclavicular izquierda con catéter con extremo distal en tronco venoso braquiocefálico izquierdo. No se observa linfonodos mediastínicos aumentados de tamaño. Esqueleto torácico sin lesiones traumáticas ni destructivas.
Impresión diagnóstica: Pequeños nódulos pulmonares derechos de aspecto indeterminado.